Descripción de hallazgos:
Se compara con tomografía computada del 23.07.2010. Han aparecido numerosas lesiones pulmonares nodulares, entre ellas una masa pulmonar central derecha de aproximadamente 6 cm. en el eje mayor la que amputa completamente el bronquio del lóbulo superior derecho. Las lesiones nodulares pre existentes han aumentado de tamaño. El mayor que medía 13 mm. de diámetro en el segmento posterior del lóbulo superior derecho actualmente mide 35 mm. de diámetro. En el lóbulo superior derecho han aparecido septos engrosados. Ha aumentado de tamaño la masa de esófago proximal. Mide aproximadamente 2.4 cm. de diámetro en el eje mayor. También se observa aumento de tamaño de adenopatías mediastínicas particularmente del grupo paratraqueal inferior derecho los que alcanzan un diámetro de aproximadamente 3.5 cm. Cámaras cardíacas de tamaño normal. Derrame pericárdico laminar. Catéter de quimioterapia insinuándose en aurícula derecha. Arteria subclavia derecha aberrante.

Impresión diagnóstica:
Control de Ca esofágico. Aumento en tamaño y número de las metástasis pulmonares y de las adenopatías mediastínicas. Las imágenes de septos engrosados en el lóbulo superior derecho pueden corresponder a manifestación de linfangitis carcinomatosa o solo a congestión linfática por obstrucción central.